TC de tórax
Antecedentes: Compromiso de conciencia estudio. Obs síndrome paraneoplásico.
Hallazgos: Tráquea y bronquios permeables. No se observan focos de condensación o nódulos sospechosos. Atelectasias posteriores bilaterales, mayor a derecha. No se observa derrame pleural. Aorta torácica y arteria pulmonar de calibre conservado. Escasas placas de ateroma en la pared aórtica. Corazón de tamaño normal. No se observan adenopatías hiliares o mediastínicas. Linfonodos cervicales inferiores y axilares normales. Estructura ósea sin lesiones destructivas o infiltrativas.
Impresión: Atelectasias basales posteriores bilaterales. Leve ateromatosis aórtica.